TOMOGRAFÍA COMPUTADA DE TÓRAX
HALLAZGOS: Árbol tráqueo-bronquial principal permeable. No se observa nódulos sospechosos. Dos focos de relleno alveolar periféricos de base pleural en el lóbulo inferior derecho. Bandas atelectásicas en el lóbulo inferior izquierdo y língula. Leve derrame pleural derecho. Corazón de tamaño normal. Pericardio sin alteraciones. Grandes vasos mediastínicos de trayecto y calibre normal. No se observa linfonodos mediastínicos aumentados de tamaño. Fractura de arcos laterales de la 3° a 8° costilla, con cabalgamiento de la 5° y 6° y aumento de volumen de las partes blandas adyacentes, todas en etapa de consolidación. Dos nódulos con densidad líquida en el tejido adiposo subcutáneo de la región dorsal superior izquierda de 30 mm y en región lumbar derecha, de 12 mm. Adelgazamiento cortical focal renal izquierdo, con algunos focos hipodensos periféricos. Líquido laminar adyacente a la cola pancreática.
IMPRESIÓN: Focos de relleno alveolar del lóbulo inferior derecho, posiblemente secundarios a contusión pulmonar. Hernia diafragmática posterior izquierda. Bandas atelectásicas del LII y língula. Fracturas costales izquierdas. Derrame pleural leve derecho. Cambios secuelares en el riñón izquierdo y líquido laminar peripancreático. Lesiones quísticas subcutáneas toracoabdominales, inespecíficas.